Hallazgos: Examen técnicamente suficiente, con opacificación subóptima de la arteria pulmonar y sus ramas, asociado a artefacto de movimiento. En estas condiciones se observa defectos de llene centrales que comprometen desde la división del tronco de la arteria pulmonar, extendiéndose hacia todos los lóbulos pulmonares. Tronco de la arteria pulmonar mide 32 mm. Restantes grandes vasos mediastínicos de trayecto y calibre normal. Dilatación de AD y VD con impronta contralateral del septum IV, relación VD/VI > a 1. Discreto derrame pericárdico. No se observa adenopatías mediastínicas. Derrame pleural leve a derecha. Vía aérea central permeable. Nódulo sólido de 9 mm (imagen 98) y otro de 4 mm (imagen 38), ambos en segmento apicoposterior del LSI. No son visibles otros nódulos es estas condiciones. Leve engrosamiento septal liso bibasal. Vidrio esmerilado en aspecto declive mayor en LID. Pequeños focos de condensación periféricos declives. Catéter yugular derecho con extremo distal en vena cava superior. Sonda enteral con extremo distal en esófago distal. No se observa lesiones óseas de aspecto agresivo.
Impresión: Tromboembolismo pulmonar bilateral masivo con sobrecarga cardíaca derecha. Signos de congestión pulmonar y leve derrame pleural derecho. Nódulos pulmonares izquierdos de naturaleza indeterminada.